TC de tórax
Hallazgos: Árbol traqueobronquial principal permeable. Ocupación parcial por contenido mucoso de la tráquea distal y bronquio izquierdo. Masa pulmonar paramediastínica compromete el lóbulo inferior izquierdo, mide 64 mm, contactando ampliamente a la aorta descendente torácica sin plano de clivaje adiposo, y la pleura mediastínica. Enfisema pulmonar moderado a severo de predominio en lóbulos superiores. Engrosamiento difuso de las paredes bronquiales de predominio en lóbulos inferiores. El esqueleto torácico no se demostró lesiones destructivas. Corazón de tamaño normal, moderada calcificación del arco, y segmento descendente de la aorta torácica, algunas placas no calcificadas de superficie irregular en la aorta descendente. Adenopatía paratraqueal inferior izquierda en mediastino.
Impresión: Neoplasia broncogénica del lóbulo inferior izquierdo. Adenopatía mediastínica. Moderado enfisema pulmonar, cambios inflamatorios difusos de la vía aérea. Ateromatosis cálcica aórtica.